Informe de TC de tórax

Descripción de hallazgos:
Vía aérea principal permeable. No se observan focos de condensación. Severo enfisema centrolobulillar y paraseptal bilateral. Los nódulos pulmonares previamente descritos han aumentado de tamaño, a modo de ejemplo el nódulo del segmento basal lateral del lóbulo inferior izquierdo mide 6 mm y medía 3 mm y el nódulo del segmento apical del lóbulo superior derecho mide 4mm y medía 2 mm. Fenómenos atelectásicos basales derechos. Derrame pleural laminar derecho, no presente en examen previo. Grandes vasos mediastínicos de trayecto y calibre conservados. Corazón de tamaño normal. Cambios post quirúrgicos de ascenso gástrico al tórax. Linfonodos mediastínicos paratraqueales inferiores bilaterales y subaórticos de hasta 10 mm. Linfonodos cervicales inferiores izquierdos de hasta 12 mm. Linfonodos subcarinales parcialmente calcificados. Pequeñas hernias diafragmáticas posteriores bilaterales con contenido adiposo.

Impresión:
Nódulos pulmonares bilaterales, algunos de mayor tamaño que en examen previo. Leve derrame pleural derecho. Enfisema pulmonar severo. Linfonodos cervicales inferiores izquierdos levemente aumentados de tamaño.